TC DE TÓRAX
HALLAZGOS: El árbol tráqueo bronquial principal se observa permeable. Opacidades lineales densas basales posteriores y en vidrio esmerilado izquierdas asociado a derrame pleural laminar. A 2,3 cm de la articulacion costovertebral de 111 y 10 cosostilla se indetifica rasgo de fractura completo. En la línea medio calvicaular, en la misma costilla se identifica otro rasgo de fractura completo, hacia posterior. Corazón de tamaño normal. No observo derrame pericárdico ni derrame pleural. No observo linfonodos mediastínicos aumentados de tamaño.
IMPRESIÓN: Foco de contusion pulmonar basal posterior izquierdo asociado a derrame pleural laminar y fracturas costales posteriores en el arco de la 11a costilla.